TOMOGRAFÍA COMPUTADA DE TÓRAX
ANTECEDENTES: Caída de caballo, TEC leve a complicado, sospecha de trauma torácico cerrado, sospecha de lesión espinal traumática.
HALLAZGOS: Vía aérea principal permeable. Secreciones en los bronquios fuentes. No se observa focos de condensación ni nódulos sospechosos. Bandas atelectásicas bibasales. No se observa neumotórax ni derrame pleural. Grandes vasos mediastínicos de calibre normal. Corazón de tamaño normal, no se observa derrame pericárdico. No se identifica adenopatías. Fractura por estallido del cuerpo vertebral T7, con pérdida de alineamiento del muro posterior vertebral y pequeños fragmentos óseos hacia el canal raquídeo y hacia anterior, con aumento de volumen y densidad las partes blandas pre y paravertebrales a este nivel. Leve deformidad de la quinta unión costocondral derecha, de aspecto secuelar traumático.
IMPRESIÓN: Fractura de T7, según lo descrito.